TC DE TÓRAX
HALLAZGOS: Traquea, vía aérea central permeable. Atelectasia pasiva de ambos lóbulos inferiores, língula y lóbulo medio, probablemente asociado a un grado de consolidación de los lóbulos inferiores. Derrame pleural bilateral de leve cuantía. Aorta torácica elongada, tortuosa y con extensa calcificación del arco y segmento descendente. Cardiomegalia global leve. No observo masas ni colecciones mediastínicas.
IMPRESIÓN: Atelectasias bibasales, signos de condensación de los segmentos basales de los lóbulos inferiores. Ateromatosis de la aorta torácica. Derrame pleural bilateral de leve cuantía.